Informe de TC de tórax

Descripción de hallazgos:
Tubo endotraqueal bien posicionado. Sonda enteral avanzada a abdomen. Focos de condensación en segmentos basales de ambos lóbulos inferiores y de segmentos anteriores de ambos lóbulos superiores y lóbulo medio, con distribución periférica y central, asociado a engrosamiento del intersticio peribronquial y escasos imágenes de septos interlobulillares. Leve derrame pleural bilateral. Linfonodos mediastínicos, hiliares y parietales de tamaño normal. Corazón de tamaño normal. No se observa derrame pericardico. Vasos mediastínicos de calibre conservado. Escasas calcificaciones parietales aórticas. Pequeña hernia hiatal paraesofagica. Estructura ósea sin alteraciones.

Impresión diagnóstica:
Focos de condensación multifocales cuya naturaleza no es posible precisar ¿neumonia multifocal? ¿hemorragia alveolar?. Escasos signos de edema pulmonar intersticial. Derrame pleural bilateral.